INFORME DE TC DE TÓRAX
HALLAZGOS: Aorta torácica de calibre normal. Vasos supraaorticos sin alteraciones. No se observa separación de la íntima ni signos de hematoma intramural. Prótesis valvular aortica. Se logra adecuado opacificación de la arteria pulmonar y sus ramas. El tronco de la arteria pulmonar mide 2,8 mm. No observo defectos de llene sugerentes de trombos. Corazón de tamaño normal. Relación VD/VI menor a uno. No se observa linfonodos mediastínicos aumentados de tamaño. Árbol tráqueo-bronquial principal permeable. Pulmones bien insuflados, sin sombras de condensación ni nódulos. No se observa derrame pleural.
IMPRESIÓN: Examen sin hallazgos patológicos.